INFORME DE TC DE TÓRAX

DESCRIPCIÓN DE HALLAZGOS:
Árbol traqueo-bronquial principal permeable. Algunas impactaciones mucosas de bronquios para el segmento posterior del lóbulo superior derecho y basal posterior derecho. Bronquiectasia cilíndrica aislada del lóbulo superior izquierdo. No se observa imágenes de condensación. Bandas atelectásicas subsegmentarias basales derecha. Persisten los nódulos centrolobulillares con distribución en "árbol en brote", en el segmento posterior del lóbulo superior derecho, sin cambios. Nódulos agrupados centrolobulillares en LID, consistentes con focos de bronquiolitis, no evidentes en estudio previo en que dicho segmento pulmonar se encontraba atelectásico. En el segmento apico posterior del lóbulo superior izquierdo se observan un nódulo pulmonar de 2 mm (imagen 88), sin variación con estudio previo. Superficies pleurales y pericardio sin alteraciones. Corazón de tamaño normal. Prótesis biológica de válvula mitral. Fino alambre de monitorización epipericárdico. Arteria vertebral izquierda con origen en arco aórtico. Resto de vasos mediastínicos de calibre y trayecto normales. Ateromatosis cálcica del arco aórtico, vasos supraaórticas y arterias coronarias. No se identifican linfonodos mediastínicos aumentados de tamaño. Mínimo enfisema centrolobulillar en el lóbulo inferior derecho, sin cambios. Esqueleto torácico sin lesiones óseas traumáticas ni infiltrativas evidentes. Suturas de esternotomía bien alineadas y continuas.

IMPRESIÓN:
Varios focos de bronquiolitis , probablemente en contexto infeccioso. Pequeño nódulo pulmonar indeterminado, sin cambios. Bronquiectasia aislada izquierda. Ateromatosis cálcica aortocoronaria.